TC DE TÓRAX
HALLAZGOS: Traquea y bronquios principales permeables, de calibre conservado. Patrón micronodular de distribución al azar (miliar), de mayor cuantía que en examen previo. Han aparecido algunos nódulos y focos de condensacion lobulillares, distribuidos en ambos pulmones. Uno de ellos en lóbulo superior izquierdo y otro en el lóbulo inferior izquierdo presenta imagen de cavitación central. Foco de condensación lingular pribroncovascular, de mayor tamaño que en estudio previo, con áreas adyacentes de vidrio esmerilado que se extienden hasta la región subpleural. Grandes vasos mediastínicos de calibre conservado. Derrame pleural laminar bilateral. Adenopatías pretraqueales, de la ventana aortopulmonar, subcarinales e hiliares sin cambios respecto a estudio anterior. Pericardio sin alteraciones. Estructura ósea sin hallazgos significativos.
IMPRESIÓN: Patrón micronodular de tipo miliar, asociado a foco de condensación, nódulos de reciente aparición y a adenopatías hilires y mediastínicas; hallazgos sugerentes de infección tuberculosa pulmonar como primera posibilidad.